Hallazgos:
Tráquea y bronquios principales permeables. Escasas secreciones traqueales. No se observa imágenes de condensación ni nódulos pulmonares sospechosos. Banda atelectásica basal izquierda. Superficies pleurales y pericardio sin alteraciones. Corazón de tamaño normal. Grandes vasos mediastínicos de calibre y trayecto conservados. No se identifican linfonodos mediastínicos aumentado de tamaño. No se observan lesiones óseas infiltrativas ni destructivas en el esqueleto torácico. Implantes mamarios bilaterales.

Impresión:
Estudio sin evidencia de diseminación torácica de primario conocido.